HALLAZGOS: Se logra adecuada opacificación de arteria pulmonar y sus ramas segmentarias. No se observan defectos de llene luminales sugerentes de trombos. Arteria pulmonar de calibre normal (22 mm) a nivel de la bifurcación. Cámaras cardiacas de tamaño normal, sin desviación septal y con relación VD/VI menor a 1. Grandes vasos mediastínicos de trayecto y calibre normal. Árbol tráqueo-bronquial principal permeable. Pulmones bien insuflados, sin imágenes de condensación. No se observa derrame pleural ni neumotórax. No se observa linfonodos mediastínicos aumentados de tamaño.
IMPRESIÓN DIAGNÓSTICA: Examen sin evidencias de tromboembolismo pulmonar.